TC DE TÓRAX

HALLAZGOS:
Examen técnicamente adecuado, con buena opacificación de la arteria pulmonar y sus ramas. Probable defectos de lleno central en la arteria para el segmento posterior del lóbulo superior derecho. Tronco de la arteria pulmonar de 29 mm de diámetro. Cámaras cardiacas de tamaño conservado, con relación VD/VI < 1. Calcificaciones en arterias coronarias Grandes vasos mediastínicos de configuración habitual. Aorta elongada con calcificaciones parietales. No se observan linfonodos mediastínicos aumentados de tamaño. Pericardio sin alteraciones. Derrame pleural bilateral de leve cuantía, algo mayor a izquierda, asociado a atelectasias pasivas. Árbol traqueo-bronquial principal permeable. Atelectasias subsegmetarias en los segmentos basales. No se observa imágenes de condensación ni nódulos sospechosos mayores 6 mm. Engrosamiento septal liso bilateral de predominio en las zonas de declive. Esqueleto torácico sin lesiones infiltrativas evidentes. Alambres de esternotomía en línea media

IMPRESIÓN:
Duduosa imagen de defecto de llene que pudiera corresponder a tromboembolismo pulmonar agudo subsegmentario, sin evidencias de hipertension pulmonar ni sobrecarga del VD o bien ser de origen artefactual. Se sugiere correlacionar con cuadro clinico. Derrame pleural bilateral de leve cuantía. Signos de edema pulmonar intersticial. Ateromatosis aortocoronaria.